Tomografía computada de tórax

Hallazgos:
Aorta torácica de calibre y trayecto conservados en todos sus segmentos. Medidas de la aorta: Segmento Medida (mm) Anillo valvular aórtico 35 Porción sinusal 30 Unión sino-tubular 32 Aorta ascendente proximal 32 Aorta ascendente distal 28 Arco aórtico transverso 25 Arco aórtico distal 28 Istmo 24 Aorta descendente 24 Aorta infradiafragmática 24 Aorta a la altura del tronco celíaco 25 Aorta a la altura de la arteria mesentérica superior 23 Aorta a la altura de las arterias renales 20 Aorta infrarrenal 19 Placas de ateroma parietales parcialmente calcificadas en aorta descendente. Orígenes de troncos supraaórticos permeables, con placa hipodensa en el origen de arteria subclavia izquierda, no significativa. Tronco de la arteria pulmonar de 23 mm de diámetro. Corazón de tamaño normal. Linfonodos mediastínicos de tamaño normal. Linfonodo hiliar izquierdo de 12 mm. Superficies pleurales y pericardio sin alteraciones. Árbol traqueo-bronquial principal permeable. Secreciones en el lumen de la tráquea y bronquio fuente derecho. Focos en vidrio esmerilado peribroncovasculares de morfología nodular en el segmento apicoposterior de lóbulo superior izquierdo, el mayor de aproximadamente 5,9 cm. Tenues opacidades en vidrio esmerilado periféricas en el lóbulo inferior derecho, de leve mayor cuantía que en examen previo. Enfisema paraseptal en lóbulos superiores. Esqueleto torácico sin lesiones. Pequeña hernia hiatal por deslizamiento. Pequeño quiste hepático de 6 mm en el segmento II. Cálculo de 2 mm en el seno renal izquierdo, no obstructivo.

Impresión diagnóstica:
Focos en vidrio esmerilado pulmonares izquierdos que pueden ser origen inflamatorio o neoplásico. Se sugiere controlar en 3 meses. Adenopatía hiliar derecha. Enfisema pulmonar. Ateromatosis aortica y de troncos supraaórticos.